Tomografía computada de tórax

Hallazgos:
Vía aérea principal permeable. Disminución de volumen del pulmón derecho, mediastino desplazado hacia la izquierda. Han aparecido opacidades en vidrio esmerilado con algunas zonas condensantes en el lóbulo superior izquierdo, de distribución peribroncovascular. Atelectasia de segmentos basales posterior y lateral del lóbulo inferior izquierdo. Moderado hidroneumotórax derecho y moderado derrame pleural izquierdo, este último sin signos de complicación, con densidad de agua. Tubo pleural ingresando por el cuarto espacio intercostal derecho, con el extremo distal en la región hiliar, en contacto con pulmón atelectásico. Neumomediastino, con una colección aérea de 49 x 47 x 104 mm, de ubicación posterior, que se extiende desde la carina hasta del hemidiafragma izquierdo. Cambios postquirúrgicos de esofagectomía, con ascenso gástrico al hemitórax derecho. Estómago sobredistendido, con hipercaptación de la mucosa, en la pared anterior del cuerpo se identifica una pequeña zona de pérdida de continuidad de su pared (imagen 184), de aproximadamente 7 mm, en contacto con el neumotórax derecho descrito. Corazón de tamaño normal. Leve cantidad de líquido pericárdico. Grandes vasos mediastínicos permeables y de calibre normal. Catéter venoso central yugular derecho con el extremo distal en la vena cava superior. No se observan linfonodos aumentados de tamaño. Extenso enfisema de las partes blandas torácicas derechas y cervical inferior, edema del tejido circundante. Esqueleto torácico sin lesiones de aspecto agresivo.

Impresión:
Cambios postquirúrgicos de esofagectomía y ascenso gástrico al tórax, con signos de perforación gástrica. Moderado hidroneumotórax derecho, neumomediastino y moderado derrame pleural izquierdo. Opacidades en vidrio esmerilado del lóbulo superior izquierdo, de probable origen inflamatorio.